HALLAZGOS:
Examen limitado por artefacto de movimiento respiratorio, el que disminuye la calidad de imagen.. Vía aérea principal permeable. Engrosamiento y calcificaciones de paredes bronquiales bronquiales difusas. Derrame pleural derecho moderado, sin signos de loculación y con densidad de lado. Condensación - Atelectasia del lóbulo medio y segmento lingular superior. Densidades nodulares centrolobulillares en los lóbulos superiores y segmentos basales del lóbulo inferior izquierdo, con pequeños focos de condensación mal definidos. No se observa neumotórax. Dilatación de la arteria pulmonar, mide 36 mm. Calcificaciones parietales aórticas y en troncos supraaórticos. Corazón aumentado de tamaño, con leve dilatación de la aurícula derecha. Leve derrame pericárdico. Extensas calcificaciones en arterias coronarias. Linfonodos mediastínicos paratraqueales superiores e inferiores bilaterales de hasta 12 mm. Fracturas no desplazadas de los arcos costales 2º al 11º derechos, los arcos cuarto al sexto en dos puntos, aunque sin desplazamiento significativo de los segmentos óseos y algunas con signos de consolidación en evolución; a izquierda fracturas no desplazadas del 2° al 8º arcos. Leve anterolistesis de C4.

IMPRESIÓN DIAGNÓSTICA:
Condensación - atelectasia de lóbulo superior derecho y língula y signos de bronquiolitis bilateral. Signos de hipertensión pulmonar. Cardiomegalia y leve derrame pericárdico. Adenopatías mediastínicas. Ateromatosis aortocoronaria. Fracturas costales bilaterales, según lo descrito.